TC DE TÓRAX
HALLAZGOS: Árbol traqueo-bronquial permeable. Parénquima pulmonar sin imágenes de condensación ni nódulos mayores a 4 mm. Persiste pequeña opacidad triangular en el segmento medial del lóbulo medio, sin cambios. Corazón de tamaño normal. No se observa derrame pericárdico. Grandes vasos mediastínicos de estructura y calibre normales. No se observa linfonodos mediastínicos mayores a 10 mm. No se observa derrame pleural. No se observan lesiones óseas destructivas. Reservorio subcutáneo torácico anterior izquierdo con catéter con extremo en vena cava superior.
IMPRESIÓN DIAGNÓSTICA: Examen sin evidencias de diseminación de enfermedad de base.